INFORME DE TC DE TÓRAX
DESCRIPCIÓN DE HALLAZGOS: Aorta torácica de trayecto y calibre conservados. Presenta leve engrosamiento parietal concéntrico de de la aorta ascendente hacia distal, que se extiende al origen de la arteria subclavia izquierda, con discreto realce, sin cambios significativos respecto a estudio previo. No se observa alteración de la densidad del tejido adiposo periaórtico. Troncos supraaórticos permeables. No se observa dilatación aneurismática de los segmentos vasculares evaluables. Medidas de la aorta: Segmento Medida (mm) Anillo valvular aórtico 24 Porción sinusal 31 Unión sino-tubular 25 Aorta ascendente proximal 31 Aorta ascendente distal 32 Arco aórtico transverso 30 Arco aórtico distal 27 Istmo 22 Aorta descendente 24 Las arterias coronarias nacen normalmente de sus respectivos senos de Valsalva. Tronco de la arteria pulmonar mide 20 mm. No se observa derrame pleural. Corazón de tamaño normal. No se observa derrame pericárdico. No se observa linfonodos mediastínicos aumentados de tamaño. Árbol traqueo-bronquial principal permeable. No se observa focos de condensación ni nódulos sospechosos. Esqueleto torácico sin lesiones traumáticas ni destructivas. Nódulo tiroideo derecho hipodenso de 9 mm, sin cambios.
IMPRESIÓN: Signos de aortitis, estable respecto a estudio previo.